INFORME DE TC DE TÓRAX

HALLAZGOS:
Extenso edema generalizado del tejido subcutáneo, y mediastínicos. Cambios postquirúrgicos del cuello inferior, con presencia de enfisema de partes blandas, que se extiende hacia mediastino superior. Derrame pleural bilateral de leve cuantía. Engrosamiento difuso del plano correspondiente al esófago torácico. Corazón y grandes vasos de calibre y trayecto conservados, ateromatosis cálcica de la pared de la aorta. Tráquea y grandes bronquios permeables. Numerosos nódulos pulmonares bilaterales de distintos tamaños , el de mayor calibre en el lóbulo superior derecho mide 7 mm (imagen 53). Engrosamiento de los septos interlobulillares e intersticio axial compatible con edema intersticial. Derrame pleural bilateral, mínimo neumotórax derecho. Pequeñas calcificaciones pleurales a izquierda.

IMPRESIÓN:
Múltiples nódulos pulmonares bilaterales sugerentes de implantes secundarios. Signos de edema pulmonar intersticial. Engrosamiento del esófago, cambios postquirúrgicos cervicales inferiores y leve neumomediastino. Ateromatosis aortocoronaria. Derrame pleural bilateral escaso.